TC DE TÓRAX

HALLAZGOS:
Examen con artefacto por movimiento respiratorio. Árbol traqueo bronquial principal permeable. Engrosamiento de las paredes bronquiales, especialmente en lóbulos superiores. Extenso patrón micronodular miliar lateral, predominantemente en los lóbulos superiores, asociado a focos de relleno alveolar peribroncovasculares en dichos lóbulos, mayor a derecha y extenso foco de condensación en el lóbulo inferior derecho. También hay un foco de condensación periférico en el lóbulo inferior izquierdo el cual presenta área mal definida de aparente densidad líquida. Derrame pleural izquierdo de leve cuantía, con engrosamiento de las hojas pleurales. No se observa derrame pericárdico. Corazón de tamaño normal. Grandes vasos mediastínicos de trayecto y calibre normales. Linfonodos mediastínicos de hasta 10 mm. Esqueleto torácico sin lesiones traumáticas ni destructivas.

IMPRESIÓN:
Compromiso micronodular y alveolar difuso bilateral, compatible con TBC. Derrame pleural izquierdo.